Informe de TC de tórax

Hallazgos:
Árbol traqueo-bronquial principal permeable. Pulmones sin imágenes de condensación. Áreas de retículo y bronquiolectasias por tracción en periferia de bases pulmonares, sin cambios. No se observa aparición de nuevos nódulos. El nódulo descrito en LSD se ve representado por una opacidad más bien lineal y de menor tamaño , alcanzando 6 mm (imagen 187), el resto no presenta modificaciones significativas respecto a estudio previo. Dos quistes del espacio aéreo en lóbulo inferior derecho, sin cambios. Superficies pleurales sin alteraciones. Corazón de tamaño normal. Dispositivo de marcapasos en tercio superior de pared torácica izquierda, con extremos distales en aurícula y ventrículo derecho. Ateromatosis calcificada aórtica, de vasos supraaórticos y arterias coronarias. No se observan linfonodos mediastínicos aumentados de tamaño. Esqueleto torácico sin lesiones traumáticas ni infiltrativas evidentes. Reservorio de quimioterapia en pared torácica derecha con extremo distal en vena cava superior. Nódulos tiroideos izquierdos, sin cambios.

Impresión diagnóstica:
Disminución de tamaño del nódulo del lóbulo superior derecho. Enfermedad pulmonar intersticial con elementos de fibrosis, estable. Ateromatosis aórto-coronaria y de vasos supraaórticos.